Informe de TC de tórax

Hallazgos:
Examen técnicamente limitado, con opacificación insuficiente de la arteria pulmonar y sus ramas. En estas condiciones, no se observan defectos de llene en el árbol arterial pulmonar. Tronco de la arteria pulmonar de 25 mm de diámetro, normal. Cámaras cardiacas de tamaño conservado, con relación VD/VI < 1. Aorta de calibre y trayecto normales. No se observa adenopatías mediastínicas. Superficies pleurales y pericardio sin alteraciones. Leve derrame pericárdico. Árbol traqueo-bronquial principal permeable. Persisten densidades lineales retráctiles apicales derechas, de aspecto secuelar, sin cambios. No se observa imágenes de condensación. Persisten nódulos pulmonares bilaterales (im 70, 75, 123, 127, 133, 203), sin cambios significativos. Esqueleto torácico sin lesiones infiltrativas evidentes. Cicatriz mamaria derecha.

Impresión diagnóstica:
Examen técnicamente limitado. En estas condiciones, no se observa signos de tromboembolismo pulmonar. Nódulos pulmonares bilaterales, de naturaleza indeterminada, sin cambios significativos. Secuelas retráctiles apicales derechas.